TC de tórax
Hallazgos: Árbol traqueo-bronquial principal permeable. Bronquiectasias y bronquiolectasias por tracción de distribución periférica, de predominio en lóbulos inferiores, mayor a derecha, asociado a retículo intralobulillar periférico con gradiente apicobasal. No se observa panalización. Algunas opacidades en vidrio esmerilado bilaterales de distribución en parche que constituyen un tenue patrón de atenuación en mosaico bilateral, inespecíficas. Nódulos sólidos de hasta 5 mm en el LSD y segmento basal anterior del lóbulo inferior derecho (im 44, 57, 82). Pequeños nódulos menores de 4 mm en los lóbulos superiores. No se observa imágenes de condensación. Superficies pleurales y pericardio sin alteraciones. Corazón de tamaño normal. Aorta y arteria pulmonar de calibre normal. Placas calcificadas aorticas y de vasos supra-aórticos. No se observa adenopatías mediastínicas ni hiliares. Algunos linfonodos axilares y cervicales inferiores menores de 10 mm. Esqueleto torácico sin lesiones traumáticas ni infiltrativas evidentes. Glándula tiroides pequeña. Granulomas calcificados esplénicos.
Impresión: Enfermedad pulmonar difusa con elementos de fibrosis, con patrón de posible UIP. Pequeños nódulos pulmonares bilaterales de naturaleza indeterminada. Ateromatosis aórtica y de vasos supra-aorticos.